ANTECEDENTES:
Obs. Enfermedad pulmonar intersticial difusa. Dolor articular.

HALLAZGOS:
Tráquea y bronquios de calibre normal, permeables. Leve engrosamiento bronquial bilateral difuso. Enfisema pulmonar paraseptal sustancial y centrolobulillar moderado difuso. Fino retículo subpleural asociado a áreas de enfisema subpleural, mayor en ambas bases sin hallazgos sugerentes de fibrosis. No se han agregado áreas de condensación. Opacidad focal irregular en segmento apicoposterior del lóbulo superior izquierdo adyacente a áreas enfisema (imagen 51). Mide 8 mm de diámetro mayor. Se identifican algunos bronquios en su interior. Superficies pleurales normales. Corazón de tamaño normal. Calcificaciones en arterias coronarias. Arteria pulmonar de calibre normal. Aorta de calibre y trayecto normales, con placas de ateroma calcificadas en las paredes. Linfonodos mediastínicos de leve mayor tamaño que lo habitual. No se identifican lesiones óseas destructivas. Leve cambios degenerativo de la columna dorsal. Como hallazgo incidental se observan hernia la pared abdominal anterior supraumbilical con contenido graso de 20 mm. Pequeñas calcificaciones retropancreáticas en segmentos visibles del abdomen.

IMPRESIÓN:
Enfisema pulmonar leve a moderado. Retículo y opacidades en vidrio esmerilado periféricos, sin hallazgos de fibrosis, que puede corresponder a una enfermedad intersticial relacionada al tabaco o eventualmente una NSIP inicial. Opacidad focal nodular irregular en el ápice del lóbulo superior izquierdo. Se sugiere control en seis meses. Ateromatosis aortocoronaria. Pequeña de la pared abdominal anterior epigástrica.